Hallazgos: Árbol traqueo-bronquial principal permeable. Pulmones sin imágenes de condensación ni nódulos sospechosos. Superficies pleurales y pericárdica sin alteraciones. Corazón de tamaño normal. Grandes vasos mediastínicos de trayecto y calibre normales. No se observa adenopatías ni masas mediastínicas. En particular, no se observa nódulos en el mediastino anterior ni signos de hiperplasia tímica. Esqueleto torácico sin lesiones.
Impresión: Examen sin hallazgos patológicos.